Descripción de hallazgos:
Árbol tráqueo-bronquial principal permeable. Pulmones de arquitectura conservada, sin focos de condensación. Algunos focos nodulares en vidrio esmerilado menores a 5 mm en el lóbulo superior derecho (imagen 118). Superficie pleural conservada, sin derrame. Corazón de tamaño normal. No se identifica derrame pleural. Signos de trombosis venosa subclavia izquierda asociado a circulación colateral local. Catéter reservorio en región pectoral izquierda. Mínima placa calcificada de arteria coronaria izquierda. Esqueleto torácico sin lesiones infiltrativas evidentes.

Impresión:
Focos de vidrio esmerilado apical derecho de aspecto inflamatorio, inespecíficos. Signos sugerentes de trombosis subclavia izquierda. Ateromatosis coronaria izquierda